Hallazgos: Vía aérea principal permeable. No se observa focos de condensación ni nódulos pulmonares de carácter sospechoso. Bandas atelectásicas bibasales. No se observa derrame pleural. Grandes vasos mediastínicos permeables y de calibre normal. Corazón de tamaño normal, no se observa derrame pericárdico. No se observaron adenopatías. Sin lesiones óseas de aspecto agresivo.
Impresión: Sin hallazgos significativos.